Hallazgos: Se logra adecuado contraste a nivel aorta, arteria pulmonar y sus ramas segmentarias. No se identifican defectos de llenado endoluminales compatibles con trombos. Arteria pulmonar de calibre normal, mide hasta 21 mm de diámetro máximo. La relación ventrículo derecho - ventrículo izquierdo es menor a 1 y no se observa desviación del tabique interventricular hacia la izquierda. Aorta toráxica y troncos arteriales supra aorticos, de calibres normales y permeables. No se identifican flaps de disección. Corazón de tamaño normal, sin derrame pericardico. Árbol tráqueo-bronquial principal de calibre normal y permeable. Pulmones bien insuflados, sin condensación. En el segmento apical del lóbulo superior derecho, existen nódulos calcificados, asociados a bandas parenquimatosas de aspecto cicatricial. No hay derrame pleural ni neumotórax. No se observa linfonodos mediastínicos mayores a 10 mm.
Impresión: Examen negativo para disección aórtica. Cambios de aspecto cicatricial apicales derechos. Correlacionar con antecedentes clínicos.